Hallazgos:
Tráquea y bronquios principales permeables. No se observa imágenes de condensación ni nódulos pulmonares sospechosos. Nódulo calcificado en lóbulo superior izquierdo, benigno. Grandes vasos mediastínicos de calibre y trayecto conservado. Corazón de tamaño normal. Pericardio sin alteraciones. No se observa derrame pleural. No se observa adenopatías mediastínicas. Esqueleto torácico sin lesiones de aspecto agresivo.

Impresión:
Examen sin hallazgos patológicos.